TC DE TÓRAX

HALLAZGOS:
Leve artefacto de movimiento. Árbol tráqueo-bronquial principal permeable. Nódulo sólido con contornos espiculados de 18 x 7 mm en el segmento basal medial del lóbulo inferior derecho, de leve menor tamaño respecto a examen previo (medía 18 x 12 mm). Ha aparecido una opacidad nodular de 5 mm en el segmento basal anterior del lóbulo inferior derecho. No se observa derrame pleural. Grandes vasos mediastínicos de trayecto y calibre normales. Pequeño defecto de llene sugerente de trombo en la rama arterial pulmonar para el segmento basal lateral del lóbulo inferior. Corazón de tamaño normal, sin derrame pericárdico. Linfonodos mediastínicos menores de 10 mm. Linfonodo hiliar derecho de 10 mm. Lesión focal esclerótica en sexto arco costal anterior derecho sin cambios significativos. Catéter venoso yugular interno izquierdo con extremo distal en vena cava superior. Nódulo hipodenso tiroideo izquierdo de 7 mm, sin variaciones.

IMPRESIÓN:
Nódulo sólido neoplásico en el lóbulo inferior derecho de leve menor tamaño que en examen previo. Opacidad nodular pulmonar derecha de naturaleza indeterminada, de reciente aparición. Imagen sugerente de tromboembolismo pulmonar subsegmentario derecho. Lesión focal esclerótica costal derecha con aspecto de implante secundario sin cambios.